INFORME DE TC DE TÓRAX

HALLAZGOS:
Vía aérea principal permeable. Marcado ascenso del hemidiafragma izquierdo. No se observa focos de condensación ni nódulos pulmonares. Bandas atelectásicas basales izquierdas. Superficie pleural lisa, sin derrame. Grandes vasos mediastínicos de calibre conservado. Corazón de tamaño normal. No se observa derrame pericárdico. No se observa adenopatías. Reservorio de quimioterapia pectoral subcutáneo izquierdo con extremo de catéter en aurícula derecha. No se observa lesiones óseas destructivas. Alambres de esternotomía continuos.

IMPRESIÓN DIAGNÓSTICA:
Ascenso diafragmático izquierdo, sugerente de parálisis diafragmática. Resto sin hallazgos significativos.